TC de tórax
Descripción de hallazgos: Árbol traqueobronquial principal permeable. Han aumentado los micronódulos de distribución perilinfática, de predominio en lóbulos superiores, algunos confluentes de hasta 12 mm (en el segmento basal posterior del lóbulo inferior derecho). No se observan imágenes de condensación. Linfonodos paratraqueales derechos, subcarinales, hiliares bilaterales aumentados de tamaño, hasta 19 mm, similares a estudio previo. Linfonodo paracardiaco derecho de 8 mm, sin cambios. Superficies pleurales y pericardio sin alteraciones. Corazón de tamaño normal. Aumento de calibre del tronco de la arteria pulmonar hasta 31 mm. Aorta de calibre y trayecto normal. Esqueleto toráxico sin lesiones infiltrativas ni traumáticas evidentes.
Impresión: Control de sarcoidosis con mayor número y extensión de micronódulos que en examen previo y adenopatías paratraqueales, subacrinales e hiliares bilaterales de similar cuantía. Leve dilatación del tronco de la arteria pulmonar.